Informe de TC de tórax
Hallazgos: Árbol traqueo bronquial principal permeable. Se observan opacidades focales periféricos , asociado a reticulo intralobulillar periféricas con bronquiolectasias por tracción . La distribución de estas lesiones es periferica y peribroncovascular sin predominio en el eje cráneo caudal. Existe un respeto relativo de los senos costofrenicos posteriores. Se observa además algunas zonas con densidades centrolobulillares. Grandes vasos mediastínicos de calibre conservado. Se observan calcificaciones en arco aórtico y sus ramas principales y en arterias coronarias. Corazón de tamaño normal. No se observan adenopatías mediastínicas. Imagen hipodensa hepática de 14 mm, que impresiona corresponder a un quiste.
Impresión: Enfermedad pulmonar difusa con elementos de fibrosis. Por la asociación con nódulos centrolobulillares y la distribución peribroncovascular en algunas zonas, cabe plantear la posibilidad de neumonia por hipersensisibildad crónica. La ausencia de panal y el respeto relativo de los senos costofrenicos posteriores son inconsistentes con patrón de UIP. Ateromatosis calcificada de aorta torácica y arterias coronarias.